DESCRIPCIÓN DE HALLAZGOS: Estudio limitado parcialmente por hipoventilación. Tráquea y bronquios principales permeables. Moderado a severo derrame pleural bilateral, que determina atelectasia completa de ambos lóbulos inferiores y subsegmentarias en lóbulos superiores, medio y língula. Se asocian algunas opacidades en vidrio esmerilado y engrosamiento liso de los septos de aspecto congestivo. No se aprecian focos de condensación ni nódulos de aspecto sospechoso. Pequeños nódulos pulmonares bilaterales calcificados, benignos. Pericardio fino, sin derrame. Silueta cardíaca aumentada de tamaño de forma global. Calcificaciones en vasos coronarios. Dispositivo de marcapasos en región pectoral izquierda, con electrodos con extremos distales en el seno venoso coronario y en ventrículo derecho. Grandes vasos mediastínicos de trayecto habitual. Leve dilatación del tronco arterial pulmonar que mide 33 mm. Aorta torácica de calibre conservado. Pequeñas calcificaciones en arteria subclavia derecha. Pequeñas adenopatías paratraqueales derechas y paraaórtica e hiliares izquierdas de hasta 11 mm. Esqueleto torácico sin lesiones infiltrativas evidentes. En segmentos visibles del abdomen se observa un cálculo calcificado intravesicular y discretos cambios edematosos difusos en el mesenterio.
IMPRESIÓN: Moderados a severo derrame pleural, con atelectasia de ambos lóbulos inferiores. Signos de congestión pulmonar. Dilatación del tronco de la arteria pulmonar, que puede traducir hipertensión pulmonar. Ateromatosis de vasos coronarios. Pequeñas adenopatías en mediastino, inespecíficas, pueden ser de origen congestivo. Colecistolitiasis.